TC de tórax
Hallazgos: Árbol traqueo-bronquial principal permeable. Pulmones adecuadamente insuflados, sin imágenes de condensación ni nódulos. Pequeña banda se atelectásicas subsegmentarias lingular y bibasales. Superficies pleurales y pericardio sin alteraciones. Corazón de tamaño normal. Grandes vasos mediastínicos de trayecto y calibre normales. No se observan linfonodos mediastínicos aumentados de tamaño. Pequeño linfonodos parcialmente calcificado un paracardíaco derecho. Fracturas lineales no desplazadas de arcos costales antero-laterales de la 3ra a la 10ma costillas. Fractura de aspecto agudo del cuerpo vertebral L1 de tipo estallido, con fragmento óseo que presenta retropulsión hacia el canal raquídeo y otro hacia anterior que impronta el ligamento longitudinal anterior, sin diástasis evidente de las apófisis espinosas que sugieran lesión de el complejo ligamentario posterior. Fractura de rasgo simple transverso del cuerpo esternal, desplazada. Incidentalmente se observa colelitiasis. En los últimos cortes del abdomen se observa una pequeña lesión redondeada del polo inferior del riñón izquierdo de 17 mm, con densidad de partes blandas.
Impresión: Fractura por estallido del cuerpo vertebral de L1, con fragmento que presenta retropulsión hacia el canal raquídeo, sin hallazgos que sugieran lesión del complejo ligamentario posterior. Fractura del cuerpo esternal. Fracturas costales derechas Pequeña lesión focal renal izquierda.